Informe de TC de tórax

Hallazgos:
Examen limitado por artefacto de movimiento. Se obtuvo buena representación del tronco y las ramas de la arteria pulmonar, hasta ramas secundarias. En ramas arteriales del segmentos basales del lóbulo inferior izquierdo se identifica defecto de llene parcial que impresiona corresponder a trombo, que se permeabiliza hacia distal. Calibre del tronco de la arteria pulmonar alcanza 2,8 cm. La relación entre el ventrículo derecho y el ventrículo izquierdo es menor a 1. No se observa derrame pericárdico. Leve derrame pleural izquierdo asociado a bandas atelectásicas bibasales e imagen de foco de condensación basal izquierdo de ubicación periférica que podría corresponder a pequeño infarto pulmonar. No se observan otros focos de condensación pulmonar. No se observa adenopatías hiliares ni mediastínicas.

Impresión diagnóstica:
TEP de ramas basales de lóbulo inferior izquierdo. Foco de condensación basal izquierdo que podrías corresponder a pequeño infarto. Bandas atelectásicas bibasales.